TC de tórax

Hallazgos:
Arbol tráqueo bronquial principal permeable. No se observan imágenes de condensación ni nódulos mayores de 5 mm en el parénquima pulmonar. Superficies pleurales y pericardio sin alteraciones. Corazón de tamaño normal. Grandes vasos mediastínicos de trayecto y calibre conservado. Ateromatosis aórtica. El tronco de la arteria pulmonar mide 24 mm. Signos cirugía de ascenso gástrico derecho. No se observa masas ni colecciones líquidas en el mediastino. No se observa linfonodos mediastínicos aumentados de tamaño. Esqueleto torácico sin lesiones destructivas.

Impresión diagnóstica:
Examen sin hallazgos de significado patológico.